TC de tórax
Descripción de hallazgos: Árbol tráqueo-bronquial principal permeable, con leve engrosamiento de las paredes bronquiales. No se observan focos de condensación. Enfisema paraseptal y centrolobulillar bilateral de predomino en lóbulos superiores. Fenómenos atelectásicos bibasales, mayores a derecha. Algunos nódulos pulmonares bilaterales menores de 4 mm, posiblemente en relación a hábito tabáquico. No se observa derrame pleural. Grandes vasos mediastínicos de trayecto y calibre normales. Ateromatosis cálcica aortocoronaria y de troncos supraaórticos. Algunos linfonodos mediastínicos e hiliares menores de 10 mm. Corazón de tamaño normal. No se observa derrame pericárdico. Extensas calcificaciones en el plano valvular mitral. Pequeña hernia hiatal por deslizamiento. Hernia diafragmática posterior bilateral, con contenido adiposo, mayor a derecha, asociada a las atelectasias basales. Fracturas costales derechas de aspecto antiguo. Aplastamiento de cuerpos vertebrales T9 y T12.
Impresión: Enfisema pulmonar. Signos de valvulopatía mitral. Ateromatosis cálcica aórtica, de troncos supraaórticos y arterias coronarias. Hernia diafragmática posterior bilateral.